TOMOGRAFÍA COMPUTADA DE TÓRAX
DESCRIPCIÓN DE HALLAZGOS: Árbol tráqueo-bronquial principal permeable. Grandes vasos mediastínicos de trayecto y calibre normales. Aorta ascendente mide 26mm, y su porción descendente alcanza los 24 mm. El tronco de la arteria pulmonar mide 24 mm. Escaso remanente tímico anterior sin variaciones con respecto a TAC previo. Pulmones bien insuflados, sin imágenes de condensación. Nódulos pulmonares sólidos, redondeados, menores de 5 mm. sin variaciones con respecto a TAC previo. No se observa derrame pleural. No se observa linfonodos mediastínicos aumentados de tamaño. Corazón de tamaño normal.
IMPRESIÓN: Nodulares pulmonares bilaterales sin variaciones con respecto a exámenes anteriores.